TOMOGRAFÍA COMPUTADA DE TÓRAX

HALLAZGOS:
Se obtuvo buena representación del tronco y las ramas de la arteria pulmonar. No se observan defectos de llenado sugerentes de trombos. Calibre del tronco de la arteria pulmonar alcanza 2,9 cm. La relación entre el diámetro del ventrículo derecho y el ventrículo izquierdo es menor a 1. Corazón aumentado de tamaño. No se observa derrame pericárdico. Leve derrame pleural bilateral, algo mayor a derecha asociado a condensaciones basales bialterales y atelectásicas segmetarias No se observa linfonodos mediastínicos mayores de 10 mm de diámetro.

IMPRESIÓN:
Examen negativo para TEP. Cardiomegalia. Condensaciones bilaterales y segmentarias asociadas a leve derrame pleural